TOMOGRAFÍA COMPUTADA DE TÓRAX

DESCRIPCIÓN DE HALLAZGOS:
Vía aérea central principal permeable. No identifico focos de condensación ni nódulos de aspecto sospechoso. Nódulo calcificado en segmento anterior del lóbulo superior derecho, benigno. Pequeñas opacidades nodulares poligonales en relación a las cisuras, con aspecto de linfonodos intrapulmonares. Corazón de tamaño normal. Grandes vasos mediastínicos de calibre y trayecto conservados. Una arteria bronquial derecha levemente dilatada de 2,5 mm, que impresiona originarse desde una arteria intercostal derecha. Superficies pleurales y pericardio sin alteraciones. No identifico adenopatías mediastínicas. Pequeños linfonodos paraaórticos derechos en relación al ligamento pulmonar de hasta 5 mm, sin cambios significativos. Esqueleto torácico sin lesiones agresivas evidentes.

IMPRESIÓN:
Estudio sin evidencia de diseminación de primario conocido.